TC de tórax

Antecedentes:
Control disección del tronco celíaco.

Hallazgos:
En el territorio vascular pulmonar no se observan defectos de llene que sugieran trombos. Dilatación de la arteria pulmonar principal izquierda, mide 31 mm. Corazón de tamaño normal. Aorta torácica de trayecto y calibre conservado, sin imágenes de hematoma, disección o úlcera penetrante. Troncos supraaórticos permeables y de calibre conservado. Linfonodos hiliares y mediastínicos normales. Tráquea y bronquios permeables. Parénquima pulmonar sin focos de condensación o nódulos mayores de 5 mm. Escasas imágenes de enfisema pulmonar Superficies pleurales normales. Estructura ósea sin lesiones en destructivas o infiltrativas.

Impresión:
Examen sin evidencia de enfermedad aórtica aguda